Informe de TC de tórax

Descripción de hallazgos:
Árbol traqueo- bronquial principal permeable. Pequeñas bronquiectasias cilíndricas bilaterales. Pulmones sin imágenes de condensación. Nódulos de 6 mm en segmento anterior de lóbulo superior izquierdo (imagen 120) y en segmento superior del lóbulo inferior izquierdo (imagen 135). Otro nódulo de 3 mm en segmento anterior del lóbulo superior derecho (imagen 129). Nódulos de 2 y 3 mm en el lóbulo medio (imagen 173 y 178). Todos los nódulos sin cambios respecto estudio previo. Superficies pleurales y pericardio sin alteraciones. Corazón de tamaño normal. Calcificación del anillo mitral. Grandes vasos mediastínicos de trayecto y calibre normales. Pequeñas placas calcificadas en arco aórtico y tronco arterial braquiocefálico. No se observa adenopatías mediastínicas. Esqueleto torácico sin lesiones traumáticas ni destructivas. Divertículos en marco colónico, sin signos de complicación.

Impresión diagnóstica:
Nódulos pulmonares bilaterales, sin cambios respecto estudio previo. Pequeñas bronquiectasias cilíndricas bilaterales. Ateromatosis aortica. Calcificación del anillo mitral. Enfermedad diverticular no complicada.